Informe de TC de tórax
Hallazgos: La pequeña opacidad nodular visible en situación paracisural derecha no presenta cambios de morfología ni tamaño al comparar con estudios previos. No se observan otros nódulos. Grandes vasos de calibre y configuración normal. Ateromatosis aórtica. No se observan linfonodos hiliares o mediastínicos aumentados de tamaño.
Impresión: Pequeño nódulo pulmonar derecho sin cambios al comparar con estudios previos.